Hallazgos:
Examen técnicamente limitado por inadecuada insuflación pulmonar dado condición del paciente. Árbol traqueo-bronquial principal permeable. Pulmones sin imágenes de condensación ni nódulos. Opacidades parcheadas en vidrio esmerilado, algunas impresionan por hipoventilación otras sugerentes de patrón en mosaico. Pequeñas bandas atelectásicas bibasales. Superficies pleurales y pericardio sin alteraciones. Corazón aumentado de tamaño. Aorta y vasos supraaórticos de trayecto y calibre normales. Placas de ateroma cálcicas aórtica y coronarias. Tronco de arteria pulmonar aumentado de calibre, mide 39 mm. No se observa evidente dilatación de arterias bronquiales. Linfonodos mediastínicos aumentados de tamaño prevasculares, ventana aortopulmonar, paratraqueales, subcarinales y paracardíaco derecho. Esqueleto torácico sin lesiones.

Impresión diagnóstica:
Dilatación del tronco de arteria pulmonar, lo que asociado a patrón en mosaico del parénquima pulmonar puede traducir hipertensión pulmonar. Cardiomegalia. Pequeñas bandas atelectásicas bibasales. Ateromatosis aortocoronaria.